Tomografía computada de tórax

Hallazgos:
Vía aérea principal permeable. Tubo traqueal con extremo distal a 15 mm de la carina. Neumotórax bilateral leve a moderado. Extenso neumomediastino, con neumopericardio. También se observa importante enfisema de partes blandas cervical inferior, con extensión a la pared torácica. Condensación - atelectasia de los segmentos basal posterior y superior del lóbulo inferior izquierdo. Leve enfisema paraseptal y trazas de enfisema centroacinar. No se observa derrame pleural. Grandes vasos mediastínicos permeables. Corazón de tamaño normal. Extensas calcificaciones en arterias coronarias. No se observa derrame pericárdico. Sonda enteral avanzada a abdomen. No se observaron linfonodos mayores de 10 mm, tampoco colecciones líquidas en el mediastino. Leve cantidad líquido los planos musculares de la región cervical inferior y pectoral izquierda, sin delimitarse colecciones. Drenaje en las partes blandas cervicales anteriores derechas. No se observan lesiones óseas de carácter destructivo.

Impresión:
Neumomediastino, neumotórax bilateral y enfisema de partes blandas cervicotorácico, según lo descrito. Tubo traqueal en posición baja. Ateromatosis coronaria. Condensación - atelectasia del lóbulo inferior izquierdo. Cambios postquirúrgicos cervicales inferiores.